Hallazgos: Árbol traqueo-bronquial principal permeable, con algunas secreciones en la tráquea. Persisten tenues opacidades reticulares, en el segmento basal posterior del LID, sin cambios. Superficies pleurales sin alteraciones. Corazón de tamaño normal, pericardio fino. Placas de ateroma calcificadas en arterias coronarias, sin cambios. Grandes vasos mediastínicos de trayecto y calibre conservados. No se observan linfonodos mediastínicos aumentados de tamaño. Signos de cambios degenerativos en la columna dorsal Persiste nódulo tiroideo izquierdo, sin cambios.
Impresión diagnóstica: Control de Ca páncreas operado Examen sin evidencias de diseminación secundaria.